Hallazgos:
Fractura de cuarto y quinto arco costal posterior derecho levemente desplazadas. Fractura desplazada de la clavícula derecha. Árbol traqueo bronquial principal permeable. Aorta torácica de calibre normal, no observo hematoma mediastínico ni periaórtico. Arteria pulmonar de calibre conservado. Corazón de tamaño normal, no observo alteraciones pericárdicas. Derrame pleural bilateral de leve cuantía, condensación atelectásica de ambos lóbulos inferiores. Pequeñas opacidades peribronquiales segmento anterior del lóbulo superior izquierdo. No observo signos de laceración pulmonar.

Impresión:
Fracturas costales. Fractura clavícula derecha. Derrame pleural bilateral. Atelectasia pasiva bibasal.